Hallazgos: Cambios quirúrgicos de lobectomía media. Ha aumentado de tamaño un nódulo en el lóbulo superior izquierdo de 4 a 7 mm (imagen 62). Se hecho evidente un nódulo de 6 mm central en el lóbulo superior izquierdo (imagen 94). Ha aparecido un nódulo de 5 mm en el segmento basal posterior derecho (imagen 206). Resto de los nódulos sin variaciones. No se observan focos de condensación. Ha disminuido el derrame pleural basal derecho. Corazón y grandes vasos sin cambios. Vía venosa en vena cava superior. Linfonodos hiliares y mediastínicos de tamaño normal. Esófago de grosor conservado. Pequeña hernia hiatal. Estructura ósea sin lesiones destructivas o infiltrativas.
Impresión diagnóstica: Nódulos pulmonares metastásicos.